TOMOGRAFÍA COMPUTADA DE TÓRAX

HALLAZGOS:
Vía aérea central permeable. Engrosamiento de paredes bronquiales de predominio en el LSD. Engrosamiento septal liso en LSD. Condensación masiforme de bordes irregulares en la periferia del segmento posterior del LSD, que contacta y retrae la pleura parietal y cisura mayor, con relace heterogéneo, mide aproximadamente 34 x 25 x 34 mm y presenta pequeño componente aéreo periférico de 10 mm. Al menos 7 nódulos sólidos bilaterales menores de 5 mm. Superficies pleurales sin alteraciones. Corazón de tamaño normal. Calcificaciones coronarias. Pericardio fino. Grandes vasos mediastínicos de trayecto y calibre normal. Tronco de la arteria pulmonar mide 25 mm. Placas de ateroma aórticas y supraaórticas. Defecto de lleve central y dilatación de la rama arterial lobar inferior derecha y semgentario apical del LSD, y lineales centrales en bifurcación de arteria interlobar derecha con extensión a ramas segmentarias lingular y lobar inferior. Adenopatías hiliares derechas hipodensas de hasta 14 mm, paratraqueales superiores e inferiores a derecha de hasta 15 mm. Bocio multinodular, nódulo de mayor tamaño a derecha de 27 mm. Calcificaciones mamarias bilaterales. Múltiples lesiones focales hipodensas en ambos lóbulos hepáticos de aspecto secundario de hasta 38 mm. Dos lesiones cuneiformes hipodensas esplénicas sugerentes de infartos. Nódulo suprarrenal derecho de 34 x 23 mm. No se observa lesiones óseas de aspecto agresivo.

IMPRESIÓN:
Tromboembolismo pulmonar lobar inferior bilateral y segmentario lingular y apical derecho, de aspecto agudo y sin signos de sobrecarga derecha. Masa de aspecto neoplásico en lóbulo superior derecho asociado a adenopatías mediastínicas e hiliares derechas y a signos de congestión linfática del mismo lóbulo. Pequeños nódulos pulmonares bilaterales, de naturaleza indeterminada. Ateromatosis aortocoronaria y supraaórtica. Bocio multinodular. Múltiples lesiones focales hepáticas de aspecto secundario. Infartos esplénicos. Nódulo suprarrenal derecho indeterminado.